Hallazgos: Se obtiene adecuada opacificación de la arteria pulmonar y sus ramas, con leve artefacto de movimiento en las bases pulmonares. No se identifican defectos de llene en el árbol arterial pulmonar que sean compatibles con trombos. El tronco de la arteria pulmonar mide 32 mm. Corazón de tamaño normal, sin derrame pericárdico. Calcificaciones coronarias y del plano valvular aórtico y mitral. Aorta torácica de calibre normal y elongada, con ateromatosis parcialmente calcificada que se extiende hacia la aorta abdominal. En segmentos visibles abdominales se identifica una dilatación aneurismática bajo la emergencia del tronco celíaco, presenta un diámetro de 28 mm y no ha variado respecto estudio previo. Algunas calcificaciones en vasos supra aórticos Adenopatía paratraqueal izquierda de 12 mm y otra hiliar derecha de 11 mm, sin cambios. Tráquea y bronquios principales permeables, con algunas secreciones traqueales y en bronquio fuente izquierdo. Mejor expansión de lóbulos inferiores, observando un foco de condensación nodular en el segmento basal posterior del LID. Finas bandas atelectásicas subsegmentarias bibasales. Enfisema centro lobulillar confluente bilateral de predominio lóbulos superiores y paraseptal leve, sin cambios. No se aprecia derrame pleural. Estructura ósea torácica sin lesiones de aspecto agresivo. Múltiples aplastamientos de los cuerpos vertebrales dorsolumbares. Secuela de fractura esternal conocida y fracturas costales izquierdas consolidadas. Elementos de osteosíntesis en cabeza humeral izquierda. Nódulos hipodensos tiroideos bilaterales. En segmentos visibles del abdomen se identifican dos cálculos vesiculares calcificados, con uno en el bacinete.
Impresión: Sin evidencia de tromboembolismo pulmonar. Foco de condensación basal derecho. Enfisema pulmonar. Ateromatosis aórtica, supraaórtica y coronaria. Dilatación del tronco de la arteria pulmonar. Resto del estudio sin variaciones significativas.